INFORME DE TC DE TÓRAX

DESCRIPCIÓN DE HALLAZGOS:
Árbol traqueo bronquial principal permeable. Pulmones adecuadamente insuflados, sin imágenes de condensación ni nódulos. Se observa predominio de opacidades en patrón reticular intralobulillar periférico subpleural, asociado a algunos bronquioloectasias principalmente localizados a nivel de língula y lóbulo superior derecho, asociado a algunas áreas de vidrio esmerilado y enfisema paraseptal mayormente en ápice derecho. Se observan algunas áreas de atrapamiento aéreo en el estudio en espiración, principalmente en segmentos basales de lóbulo inferior izquierdo. Superficies pleurales y pericardio sin alteraciones. Corazón de tamaño normal. Grandes vasos mediastínicos de trayecto normal. Aorta con algunas placas ateromatosas calcificadas marginales. Ateromatosis cálcica del tronco de la arteria coronaria izquierda. Aorta ascendente mide 37 mm, aorta descendente 27 mm, y el tronco de la arteria pulmonar mide 32 mm, levemente dilatado. No se observan linfonodos mediastínicos mayores a 10 mm. Esqueleto torácico sin lesiones destructivas.

IMPRESIÓN:
Los hallazgos corresponden a una enfermedad pulmonar difusa fibrosante, no consistente con UIP, que puede estar relacionado con los antecedentes clínicos de artritis reumatoide. Leve dilatación del tronco de la arteria pulmonar. Enfisema paraseptal, principalmente en el segmento apical derecho. Ateromatosis aortocoronaria.